Informe de TC de tórax

Hallazgos:
Árbol tráqueo-bronquial principal permeable. Grandes vasos mediastínicos de trayecto y calibre normal. Placa de ateroma calcificadas en arterias coronarias. Pulmones bien insuflados, sin imágenes de condensación ni nódulos. Enfisema centrolobulillar leve. No se observa derrame pleural. No se observan linfonodos mediastínicos aumentados de tamaño. Corazón de tamaño normal.

Impresión diagnóstica:
Examen sin evidencia de diseminación en tórax. Enfisema centrolobulillar leve. Ateromatosis coronaria.